Hallazgos:
Tráquea y bronquios principales permeables. Leve engrosamiento de las paredes bronquiales bilateral. No se observan focos de condensación pulmonar. Tampoco nódulos pulmonares sospechosos. Atelectasias subsegmentarias bibasales. Leve enfisema paraseptal. Corazón de tamaño normal. Lipomatosis mediastínica. Grandes vasos mediastínicos de trayecto calibre normales. No se observan linfonodos mediastínicos ni hiliares aumentados de tamaño.

Impresión diagnóstica:
Se confirma la sospecha de lipomatosis mediastínica como responsable del ensanchamiento mediastínico visible en radiografía simple.